TC de tórax

Hallazgos:
Arbol traqueobronquial principal permeable. Distorsión de los lúmenes bronquiales con algunos segmentos ocluidos, que compromete principalmente al bronquio intermediario, lobar medio e inferior a derecha. Atelectasia cicatricial lobar del lóbulo inferior derecho asociado a bronquiectasias quísticas y varicosas, el lóbulo superior derecho también presenta numerosas bronquiectasias, y se ve con importante disminución de volumen. El resto del parénquima a derecha muestra importante hiperinsuflación compensatoria, con escasas imágenes vasculares. Campo pulmonar izquierdo presenta escasas opacidades centrolobulillares ramificadas, banda atelectásica lingular superior, no se observan bronquiectasias izquierdas. En el mediastino no se ve adenopatías, la aorta y la arteria pulmonar son de calibre normal. Marcapaso-desfibrilador en la pared torácica superior izquierda, que tiene coils de estimulación a nivel de la vena cava superior y ventrículo derecho, y electrodos epicárdicos para el VI. No observo calcificaciones pericárdicas. En los cortes que incluyen abdomen llama la atención la presencia de esteatosis hepática.

Impresión:
Importantes cambios cicatriciales que comprometen más que nada el campo pulmonar derecho asociado a abundantes bronquiectasias. Las densidades centrolobulillares ramificadas descritas en campo izquierdo apuntan a un compromiso de la vía aérea pequeña.